Informe de TC de tórax
Hallazgos: En el territorio vascular pulmonar no se observan defectos de llene que sugieran tromboembolismo. El tronco de la arteria pulmonar principal mide 27 mm. Corazón de tamaño normal. La relación ventrículo derecho-ventrículo izquierdo es menor de 1. Linfonodos hiliares y mediastínicos normales. Parénquima pulmonar de estructura conservada, sin focos de condensación. Leve engrosamiento bronquial bilateral. No se observa derrame pleural.
Impresión: Examen sin hallazgos sugerentes de tromboembolismo pulmonar.